INFORME DE TC DE TÓRAX
DESCRIPCIÓN DE HALLAZGOS: Arbol traqueo-bronquial principal permeable, con algunas secreciones en su lumen. Enfisema centrolobulillar y presencia de bulas en forma bilateral. Opacidades en banda en el ápice izquierdo de aspecto cicatricial. No se observan imágenes de condensación. Los nódulos pulmonares que se controlan no presentan cambios respecto a su examen previo manteniendo sus mismas características de atenuación y tamaño. No han aparecido nuevas lesiones. No se observan linfonodos mediastínicos aumentados de tamaño. Corazón de tamaño normal. Pericardio sin alteraciones. Grandes vasos mediastínicos de trayecto y calibre normales, permeables. No se observa derrame pleural. Leves cambios degenerativos de columna lumbar. Nódulo tiroideo derecho de similares características respecto al examen previo.
IMPRESIÓN: Control de nódulos pulmonares sin cambios respecto al examen previo. Enfisema pulmonar y cambios cicatriciales en el lóbulo superior izquierdo, sin cambios respecto a examen previo.